Informe de TC de tórax

Descripción de hallazgos:
Arteria pulmonar adecuadamente contrastada, aumentada de calibre, mide 3.1 cm a nivel del tronco. No se observan defectos de llene sugerentes de tromboembolismo pulmonar hasta arterias segmentarias. Existe severo derrame pleural derecho asociado a atelectasia completa del lóbulo inferior, del segmento lateral del lóbulo medio y segmentos apical y posterior del lóbulo superior. Se observa también derrame pleural izquierdo que es de moderada cuantía, asociado a atelectasias basales. Tenues focos de condensación pulmonares izquierdos. Corazón de tamaño normal. Aorta de calibre conservado, placas de ateroma calcificadas en la pared en arco nórtico. Adenopatías en ventana aorto pulmonar, periesofágicos, pre-traqueales, subcarinales e hiliares. Enfisema paraseptal leve.

Impresión:
Examen negativo para tromboembolismo pulmonar. Severo derrame pleural derecho con atelectasia completa del lóbulo inferior y parcial de lóbulos superior y medio. Moderado derrame pleural izquierdo con atelectasias basales. Signos de hipertensión pulmonar. Adenopatías mediastínicas e hiliares. Leve enfisema paraseptal